Tomografía computada de tórax

Hallazgos:
Vía aérea central permeable. Pulmones insuflados, sin condensación, ni nódulos sospechosos. Las superficies pleurales, y el pericardio no muestran alteraciones. Corazón y vasos mediastínicos de calibre y trayecto habituales. No se demostró adenopatías mediastínicas. En vena cava inferior se observa un filtro.

Impresión:
Sin evidencia de diseminación torácica.